TOMOGRAFÍA COMPUTADA DE TÓRAX
HALLAZGOS: Tráquea y bronquios permeables y de calibre normal. Secreciones bronquiales derechas. Opacidades lineales de aspecto cicatricial apical bilateral. Severo enfisema pulmonar centrolobulillar y paraseptal mayor en los lóbulos superiores. Leve neumotórax derecho. Tubo de drenaje pleural con extremo a la altura del arco aórtico hacia anterior. La aorta ascendente mide 39 mm y la descendente 31 mm. El tronco de la arteria pulmonar principal mide 27 mm. Corazón de tamaño normal. Placas de ateroma calcificadas en cayado aórtico, tronco supra aórticos y arterias coronarias. Leve derrame pericardico. Linfonodos mediastínicos de tamaño normal. Glándula tiroides aumentada de tamaño con extensión intratorácica y con nódulos en su espesor, dos de ellos parcialmente calcificados. Nódulo de 4 cm en la glándula suprarrenal izquierda, con densidades en rango adiposo en su espesor. Cálculos renales izquierdos parcialmente visualizados en los cortes disponibles. Moderado enfisema subcutaneo derecho.
IMPRESIÓN: 1. Severo enfisema pulmonar centrolobulillar y paraseptal. 2. Neumotórax derecho en tratamiento. 3. Moderado enfisema subcutáneo derecho. 4. Arterioesclerosis aórtica y de arterias coronarias. 5. Leve derrame pericárdico. 6. Adenoma suprarrenal izquierdo. 7. Litiasis renal izquierda. 8. Bocio multinodular.